Informe de TC de tórax
Hallazgos: Tráquea y bronquios principales permeables, de calibre normal. Múltiples focos en vidrio esmerilado algunos de ellos redondeados de predominio periférico en todos los lóbulos pulmonares. Se asocian a áreas de condensación en ambos lóbulos inferiores. No se observa derrame pleural ni neumotórax. No se observa linfonodos mediastínicos mayores de 10 mm. Corazón de tamaño normal. Sin derrame pericárdico. Placas calcificadas en vasos coronarios Tronco de la arteria pulmonar de 29 mm. Restantes grandes vasos mediastínicos de trayecto y calibre normal. Ateromatosis aortica. Esqueleto torácico sin lesiones infiltrativas ni traumáticas evidentes. Espondilosis dorsal.
Impresión: Hallazgos descritos son altamente sugerentes de neumonía por covid-19. Leve dilatación del tronco de la arteria pulmonar. Ateromatosis aortocoronaria.